Hallazgos:
Árbol traqueo-bronquial principal permeable. Pulmones sin imágenes de condensación, con algunos fenómenos hipoventilatorios en base izquierda. Los nódulos descritos en el segmento superior del LID paracisural y los otros dos nódulos del LID no han mostrado variaciones significativas. No han aparecido nuevos nódulos. Imagen quística pulmonar de 6 mm en el LID, sin cambios. Superficies pleurales y pericardio sin alteraciones. Corazón de tamaño normal. Grandes vasos mediastínicos de trayecto y calibre normales. El tronco de la arteria pulmonar mide 25mm de diámetro. No se observan linfonodos mediastínicos aumentados de tamaño. Esqueleto torácico sin lesiones de aspecto agresivo. Reservorio de quimioterapia en región pectoral izquierda, con extremo de catéter en vena cava superior. Nódulo tiroideo izquierdo de 7 mm, sin cambios.

Impresión:
Examen sin cambios significativos respecto a estudios previos.